TC DE TÓRAX
DESCRIPCIÓN DE HALLAZGOS: Examen técnicamente adecuado, con buena opacificación de la arteria pulmonar y sus ramas. No se observan defectos de llene en el árbol arterial pulmonar compatibles con trombos. Tronco de la arteria pulmonar de 29 mm de diámetro. Cámaras cardiacas de tamaño conservado, con relación VD/VI < 1. Grandes vasos mediastínicos sin alteraciones. No se observan linfonodos mediastínicos aumentados de tamaño. Derrame pleural leve bilateral. Neumotórax leve izquierdo y laminar en apice derecho. Tubo de drenaje pleural izquierdo con extremo distal en la región anterosuperior del espacio pleural. Leve derrame pericardico. Escaso neumomediastino anteriosuperior. Extenso enfisema subcutáneo cervical y de la pared toracoabdominal bilateral. Árbol traqueo-bronquial principal permeable. Atelectasia-condensación del lóbulo inferior derecho. Persisten los focos de relleno alveolar periféricos cavitados en ambos lóbulos superiores, de discreto mayor tamaño y con mayor componente aéreo. Cambio postquirúrgicos bibasales. Esqueleto torácico sin lesiones traumáticas ni infiltrativas evidentes.
IMPRESIÓN: Examen sin evidencias de tromboembolismo pulmonar. Atelectasia-condensación del lóbulo inferior derecho. Lesiones cavitadas en lóbulos superiores en el contexto de neumonía necrotizante. Cambios postquirúrgicos bibasales. Leve neumotórax bilateral de mayor magnitud a izquierda. Leve derrame pleural bilateral y pericárdico. Extenso enfisema subcutáneo cervical y de pared toracoabdominal bilateral y leve neumomediastino.